Tomografía computada de tórax

Hallazgos:
Arteria pulmonar permeable, de calibre normal. Se observa un defecto de llene central que oblitera el lumen de la arteria para el segmento basal anteromedial izquierdo, asociado a leve dilatación de dicha rama. Aorta permeable, se observa dilatación de la aorta ascendente que mide 4,4 cm, sin imágenes sugerentes de disección ni hematomas intramurales. Desde la aorta descendente proximal, adyacente a la emergencia de la arteria subcalvia izquierda se origina un tronco arterial que da origen a ambas arterias bronquiales, la que presenta dos dilataciones saculares de hasta 8 mm, la más distal previo a la bifurcación de la carina, presenta un flap de disección, con lumen falso y verdadero permeables. Cámaras cardíacas de tamaño normal. No se observa derrame pericárdico. Relacion VD/VI menor a 1. No se observan adenopatías mediastínicas. Tráquea y bronquios principales permeables. Pulmones bien insuflados. No se observan focos de condensación. No se observa derrame pleural ni neumotórax. Incidentalmente, en los cortes abdominales, se observa dilatación aneurismática del segmento proximal del tronco celíaco que mide hasta 13 mm, con una placa hipoecogénica, hacia su aspecto lateral izquierdo, asociado a aumento de la atenuación del tejido adiposo circundante. Se observa además un flap disección de la arteria mesentérica superior, con lumen falso parcialmente trombosado, asociado a disección de una rama más distal de dicha arteria. Mínima cantidad de líquido perirrenal izquierdo y zona de adelgazamiento parenquimatoso focal en el tercio superior del riñón ipsilateral.

Impresión:
Tromboembolismo pulmonar segmentario de aspecto agudo, sin signos sugerentes de sobrecarga del VD. Dilatación de la aorta ascendente. Dilataciones aneurismáticas y flap de disección en tronco de arterias bronquiales. Aneurisma de tronco celíaco y disección de arteria mesentérica superior.